Descripción de hallazgos:
Vía aérea principal permeable. No se observa focos de condensación ni nódulos pulmonares mayores de 4 mm. No se observa derrame pleural. Grandes vasos del mediastino permeables y de calibre conservado. Corazón de tamaño normal. Presencia de tejido tímico en mediastino anterior. No se observa adenopatías mediastínicas ni hiliares. Esqueleto torácico sin lesiones destructivas.

Impresión:
Sin evidencias de diseminación secundaria.